Descripción de hallazgos: Árbol traqueo-bronquial principal permeable. Engrosamiento de las paredes bronquiales leve. Dos nódulos de 2 mm en el segmento anterior del lóbulo superior derecho (imágenes 80 y 83), inespecíficos. Nódulos calcificados menores a 2 mm bilaterales, benignos. Lesión ovalada con densidad de tejido adiposo en el segundo espacio intercostal derecho, de aproximadamente 15 x 20 x 20, entre los músculos intercostales, con una aparente fina cápsula, sin compromiso óseo. Imágenes aisladas de enfisema centrolobulillar en el lóbulo inferior derecho. Superficies pleurales y pericardio sin alteraciones. Corazón de tamaño normal. Linfonodos mediastínicos subcarinal de hasta 10 mm. Linfonodo paracardiaco derecho de hasta 6 mm. Linfonodos hiliares bilaterales de hasta 15 mm. Grandes vasos mediastínicos de trayecto y calibre normales. Leve ateromatosis cálcica aórtica. Esqueleto torácico sin lesiones traumáticas ni infiltrativas evidentes. Hernia diafragmática posterior derecha con contenido adiposo.
Impresión: Adenopatías hiliares y mediastínicas. Lesión de estirpe lipomatosa en las partes blandas del segundo espacio intercostal derecho, posiblemente lipoma.